Descripción de hallazgos:
Adecuado contraste de la arteria pulmonar y sus ramas, no se observa trombos. Corazón de tamaño normal. No se observa derrame pericárdico. Aorta permeable y de calibre normal, con placas de ateroma calcificadas en el arco. No se observa derrame pleural ni adenopatías. Se han resuelto las condensaciones bilaterales, persisten opacidades en vidrio esmerilado tenues periféricas bilaterales, mayores en los lóbulos superiores. Sin lesiones óseas de carácter agresivo.

Impresión:
Sin evidencias de TEP. Significativa resolución de la neumonía multifocal, según lo descrito.